Informe de TC de tórax
Hallazgos: Árbol traqueo-bronquial principal permeable. Bronquiectasias cilíndricas del segmento medial del lóbulo medio, en este segmento han disminuido significativamente las opacidades en vidrio esmerilado presentes en estudio previo, persiste una atelectasia subsegmentaria asociada a calcificación parenquimatosa de aspecto residual. No observo nuevos focos de consolidación o vidrio esmerilado. Leve dilatación bronquial cilíndrica en la língula, sin cambios. Superficies pleurales y pericardio sin alteraciones. Aumento de tamaño de aurícula izquierda. Resto de cavidades cardíacas de tamaño normal. Calcificaciones de la válvula mitral. Placas calcificadas de arterias coronarias. Grandes vasos mediastínicos de trayecto y calibre normales. Tronco de la arteria pulmonar mide 21 mm. no hay imágenes de tromboembolismo. Ambas arterias bronquiales nacen de la cara lateral derecha de la aorta descendente proximal, la bronquial izquierda es de calibre normal, mientras la bronquial derecha se aprecia moderadamente hipertrófica. No se observan linfonodos mediastínicos aumentados de tamaño. Esqueleto torácico sin lesiones traumáticas ni infiltrativas evidentes. Nódulo suprarrenal izquierdo sin cambios.
Impresión diagnóstica: Bronquiectasias de predominio en lóbulo medio, de cambios. Resolución de focos en vidrio esmerilado del lóbulo medio. Hipertrofia de arteria bronquial derecha. Ateromatosis de arterias coronarias. Crecimiento de aurícula izquierda, calcificación parcial válvula mitral.